TC de tórax
Antecedentes: Aneurisma torácico operado.
Hallazgos: Aorta torácica de trayecto tortuoso con diámetros de su: Anillo valvular 24 x 27 mm. Porción sinusal 38 mm Unión sino tubular 30 x 33 mm Aorta ascendente de 34 x 33 mm Arco aórtico proximal de 34 x 35 mm. Arco aórtico su porción distal 37 x 39 mm en la inserción proximal de la endoprotesis. Troncos supraaórticos con secuencia de origen convencional, presentando ateroma leve no obstructivo. La subclavia izquierda se originan del límite de inserción de la endoprótesis, presentando flujo anterógrado adecuado con buena representación distal. Aorta descendente con endoprotesis bien expandida, con elementos indemnes, excluyendo parcialmente aneurisma. En relación al sello distal se observa amplia fuga de medio de contraste con flujo reverso hacia el lumen excluido configurando un endoleak tipo I B, a este nivel el diámetro total de la aorta es de 52 mm, y el lumen permeable de 30 mm. En la aorta descendente distal recupera calibre normal de modo que mide 27 x 29 mm a altura del diafragma Aorta a altura del tronco celiaco 28 x 26 mm Ateromatosis aórtica difusa calcificada inferior a la protesis. Puente mamario interno izquierdo ampliamente permeable. Corazón de tamaño normal. Ateromatosis calcificada severa de arterias coronarias. No se observan linfonodos mediastínicos aumentado de tamaño. Pericardio fino. No se observa derrame pleural. Tronco arteria pulmonar de 26 mm de diámetro. Vía aérea principal permeable. No se observa focos de condensación. Ni nódulos pulmonares mayores de 5 mm. Bronquiectasias cilíndricas basales bilaterales y reticulo. Pequeños quistes y retículo en el segmento anterior del lóbulo superior izquierdo. Fractura por aplastamiento del cuerpo vertebral de T7. No se observan otras lesiones óseas traumáticas ni destructivas en esqueleto torácico
Impresión: Endoprótesis de aorta torácica descendente con endoleak tipo I B. Enfermedad pulmonar difusa y bronquiectasias cilíndricas bibasales. Ateromatosis aórtica y coronaria, puente mamario interno izquierdo permeable. Fractura por aplastamiento de T7.